Informe de TC de tórax

Hallazgos:
Masa pulmonar de aspecto neoplásico hiliar derecha que se extiende hacie el segmento lateral del lóbulo medio, mide aproximadamente 8 cm x 4,4 cm en sus ejes transversal y anteroposterior respectivamente produce estenosis de los bronquios lobares medio, lobar inferior derecho. Nódulo pulmonar sólido de 11 mm en el segmento apical del lóbulo superior derecho, de bordes bien definidos. Enfisema centrolobulillar y paraseptal de predominio en ambos lóbulos superiores. No se identifican imágenes de condensación. Vidrio esmerilado bibasal en los segmentos posteriores. Tráquea con apariencia sable con escasas secreciones en su interior. Engrosamiento pleural bilateral nodular y irregular en ambos ápices Pericardio sin alteraciones. Corazón de tamaño normal. Masa hipodensa mediastininica dada por adenopatías probablemente necróticas que compromete en mediastino medio y anterior. Produce compresión de la vena cava inferior y la desplazada hacia lateral y de la vena pulmonar superior derecha. El tronco de la arteria pulmonar dilatado de hasta 31 mm. compresión de vena cava superior. El resto de los grandes vasos mediastínicos son de trayecto y calibre normales. Esqueleto torácico sin lesiones traumáticas ni infiltrativas evidentes. Higado aumentado de tamaño con múltiples lesiones focales de aspecto neoplásico

Impresión:
Masa pulmonar hiliar derecha de aspecto neoplásico que se extiende hacia el lóbulo medio. Nódulo pulmonar apical sólido derecho. Engrosamiento pleural nodular e irregular bilateral, que puede ser neoplásico. Enfisema centrolobulillar y paraseptal difuso. Dilatación de la arteria pulmonar probablemente secundaria a hipertensión pulmonar. Adenopatías paratraqueales superiores y prevasculares. Leve compresión de vena cava superior y vena pulmonar superior derecha por masa de adenopatías hipodensas probablemente necróticas Hepatomegalia con multiples lesiones focales que impresionan de origen metastásico